Tomografía computada de tórax
Hallazgos: Se obtuvo adecuada representación del tronco y las ramas de la arteria pulmonar. No se observan defectos de llene sugerentes de trombos. Árbol tráqueo-bronquial principal permeable. La aorta ascendente mide 27 mm y la descendente 23 mm. El tronco de la arteria pulmonar mide 2,3 cm. Ductus arterioso persistente tipo C de Krichenko, permeable, sin signos de estenosis. El diámetro del extremo aórtico mide 7 x 3 mm y del extremo pulmonar 4 x 2 mm. Pulmones bien insuflados, sin imágenes de condensación ni nódulos. No se observa derrame pleural. No se observa linfonodos mediastínicos aumentados de tamaño. Corazón de tamaño normal alto.
Impresión: Ductus arterioso persistente, permeable tipo C según la clasificación de Krichenko